TC de tórax

Hallazgos:
Tráquea y bronquios principales permeables. Escasas secreciones no obstructivas traqueales. Pulmones de arquitectura conservada, no presentan condensaciones. Nódulos sólidos de 5 mm en el segmento apical del lóbulo superior derecho (imagen 32). Dos nódulos de 3 mm en el segmento basal lateral del lóbulo inferior izquierdo (imágenes 204 y 200). Otro pequeño nódulo también el segmento lateral del lóbulo medio de 3 mm (imagen 148). Varios nódulos peribroncovasculares sólidos de hasta 6 mm en el segmento lateral del lóbulo medio (168) y la língula (163). Engrosamientos pleurales nodulares apicales derechos y otros pequeños nódulos subpleurales bilaterales en lóbulos inferiores. Enfisema centrolobulillar leve de predominio basal bilateral. Superficies pleurales sin engrosamiento ni derrame. Adenopatía hiliar derecha de 10 mm. Varios linfonodos paratraqueales inferiores, menores a 10 mm. Linfonodos subaórtico de 12 mm. Bocio con extensión intratorácica, destaca en lóbulo izquierdo un gran nódulo de 53 mm hipodenso, que desplaza tráquea y estructuras vasculares. Grandes vasos de trayecto y calibre conservado. Ateromatosis cálcica de la aorta. Esófago dilatado con contenido aéreo, se observa engrosamiento concéntrico del esófago distal y de la unión esofago - gástrica, compatible con antecedentes. No se observa lesiones óseas infiltrativas.

Impresión:
Nódulos pulmonares bilaterales, sospechosos de implantes secundarios. Adenopatías hiliares derechas y mediastínica subaórtica. Leve enfisema pulmonar. Engrosamiento del esófago distal, compatible con diagnóstico de referencia. Masa tiroidea izquierda con extensión intratorácica.